Tomografía computada de tórax

Hallazgos:
Examen muy limitado por artefacto de movimiento. Árbol traqueo-bronquial principal permeable. Tráquea con configuración en “vaina de sable”. Engrosamiento bronquial asociado a algunas impactaciones mucosas. Signos de enfermedad pulmonar fibrosante difusa, caracterizada por la presencia de reticulo centrolobulillar de predominio periférico, con gradiente apico- basal, bronquiectasias por tracción y extenso vidrio esmerilado principalmente en los segmentos posteriores, sin evidencias claras de panal. Focos de condensación lingular y basal posterior derecho. No observo derrame pleural. Leve cantidad de derrame pericárdico. Corazón de tamaño normal. Calcificaciones en arterias coronarias Grandes vasos mediastínicos de trayecto y calibre normales. Ateromatosis aórtica. Linfonodos hiliares prominentes de hasta 9 mm. Esqueleto torácico sin lesiones infiltrativas evidentes.

Impresión:
Focos de condensación basal posterior derecho y lingular. Signos de bronquiolitis infecciosa. Enfermedad pulmonar difusa. En caso de ser clínicamente necesario repetir al ceder el cuadro infeccioso. Leve cantidad de derrame pericárdico. Ateromatosis aorto-coronaria.